Tomografía computada de tórax

Hallazgos:
Examen técnicamente adecuado, con buena opacificación de la arteria pulmonar y sus ramas. No se observan defectos de llene endovasculares en el árbol arterial pulmonar. Tronco de la arteria pulmonar de 2,5 cm. Relación ventrículo derecho / ventrículo izquierdo menor de 1. En relación al arco aórtico se mantiene la imagen de defecto de llene compatible con trombo pediculado que mide 23 mm aproximadamente con márgenes mal definidos y de menor densidad. Aorta abdominal y arterias iliacas comunes, iliacas internas e iliacas externas permeables y de calibre conservado. Tronco celíaco de calibre conservado, permeable. Arteria mesentérica superior permeable, sin áreas de estenosis. Arteria mesentérica inferior permeable. Arterias renales permeables, de calibre conservado, sin áreas de estenosis. No se identifican formaciones aneurismáticas. Corazón de tamaño normal. Árbol tráqueo bronquial principal permeable. Pulmones adecuadamente insuflados, sin imágenes de condensación. Se identifica un foco de opacidades centrolobulillares con morfología en árbol en brote en el segmento ápico posterior del lóbulo superior izquierdo. Riñones normosituados, de tamaño y forma normales. El riñón izquierdo presenta nefrograma estriado con el medio de contraste. En el tercio inferior se observa menor realce del parénquima. No se observa nefrolitiasis, hidronefrosis ni colecciones peri renales. Asas de intestino y colon de calibre conservado.

Impresión:
Trombo agudo en arco aórtico que impresiona de menor densidad en relacion a examen anterior. Áreas de isquemia - hipo perfusión renal izquierdo compatible con infarto multisegmentarios que se mantienen de similares características a examen previo.